TOMOGRAFÍA COMPUTADA DE TÓRAX
DESCRIPCIÓN DE HALLAZGOS: Examen técnicamente adecuado, con buena opacificación de la arteria pulmonar y sus ramas. No se observan defectos de llene en el árbol arterial pulmonar compatibles con trombos. Tronco de la arteria pulmonar de 28 mm de diámetro. Cámaras cardiacas de tamaño conservado, con relación VD/VI < 1. Grandes vasos mediastínicos sin alteraciones. No se observan linfonodos mediastínicos aumentados de tamaño. Superficies pleurales y pericardio sin alteraciones. En particular no se identifica derrame pleural ni pericárdico. Árbol traqueo-bronquial principal permeable. Pulmones adecuadamente insuflados, sin imágenes de condensación ni nódulos pulmonares de carácter sospechoso mayores de 5 mm. Pequeñas opacidades nodulares en vidrio esmerilado agrupadas en lóbulo superior derecho (imagen 90) y tenues focos de opacidad en vidrio esmerilado en língula y en la región central del lóbulo inferior izquierdo a nivel de la bifurcación de los segmentos basales. Imágenes quísticas aéreas de pared imperceptible, todas menores de 1 cm, localizados en el segmento posterior del lóbulo superior derecho y basal posterior del lóbulo inferior derecho. Esqueleto torácico sin lesiones destructivas ni infiltrativas evidentes.
IMPRESIÓN: Examen sin evidencias de tromboembolismo pulmonar. Pequeñas opacidades nodulares y focos en vidrio esmerilado pudieran ser de origen inflamatorio infeccioso. Correlacionar con antecedentes clínicos. Quistes pulmonares derechos.